Informe de TC de tórax

Hallazgos:
Árbol traqueo-bronquial principal permeable. No se observa focos de condensación. Opacidad en vidrio esmerilado en LID en relación a osteofito prominente. Se observa dos nódulos de 4 mm: uno en vidrio esmerilado en el segmento apical del LSD (imagen 92) y otro en el segmento lateral LM (imagen 163), sin cambios. No se observa nuevos nódulos. Grandes vasos mediastínicos de trayecto y calibre normales. El tronco de la arteria pulmonar mide 26mm. Placas ateromatosas aórticas hipodensas, con algunas calcificaciones. Corazón de tamaño normal. Calcificación del anillo mitral. Superficies pleurales y pericardio sin alteraciones. No se observa adenopatías mediastínicas. Esqueleto torácico sin lesiones traumáticas ni infiltrativas evidentes. Cambios degenerativos de columna dorsal. Mastectomía izquierda. Ya no se observa nódulo subcutáneo en relación a cicatriz quirúrgica previamente descrito. Opacidad de densidad partes blandas en la región retroareolar derecha de 24 mm, sin cambios significativos.

Impresión:
Nódulo retroareolar derecho, sin cambios. Pequeños nódulos pulmonares derechos, indeterminados. Ateromatosis cálcica aórtica.